Hallazgos:
Tubo endotraqueal a 2.7 cm. de la carina. Arbol tráqueo bronquial principal permeable, con engrosamiento a nivel central asociado a secreciones que obstruyen parcialmente el bronquio fuente derecho. Se observa un gran foco de condensación en el lóbulo inferior izquierdo y otros múltiples focos a nivel de ambos lóbulos superiores e inferior derecho, muchos de los cuales presentan una configuración nodular con vidrio esmerilado en su periferia, evidenciándose cavitación de algunos, principalmente en el segmento superior del lóbulo inferior derecho. Existe un patrón de vidrio esmerilado que predomina en relación a radiografía de tórax portátil del 04.05.2011. Se evidencia una progresión significativa de la condensación del lóbulo inferior izquierdo. No se evidencia derrame pleural ni neumotórax. Vía venosa subclavia derecha con extremo distal insinuándose en aurícula derecha. Vía venosa yugular izquierda con extremo distal a nivel de vena cava superior. Sonda de alimentación enteral con extremo distal en fondo gástrico. Grandes vasos mediastínicos de calibre y trayecto normal. Silueta cardíaca dentro de límites normales.

Impresión:
Condensaciones multifocales, que pueden estar en el contexto de aspergilosis angio invasiva. No se posible descartar una infección sobre agregada principalmente en lóbulo inferior izquierdo dada la progresión que ha tenido en el tiempo.